HALLAZGOS: Árbol tráqueo bronquial permeable. No se observan focos de condensación ni nódulos sospechosos. No se observa derrame pleural. Corazón de tamaño normal. No se observa derrame pericárdico. Grandes vasos mediastínicos de trayecto y calibre normal. Escasas placas calcificadas aórticas. No se observan linfonodos mediastínicos aumentados de tamaño. Nódulo tiroideo izquierdo de 30 mm, de leve mayor tamaño que en estudio previo. Esqueleto torácico sin lesiones infiltrativas evidentes.
IMPRESIÓN: Examen sin evidencias de diseminación intratorácica de primario conocido. Nódulo tiroideo izquierdo, de leve mayor tamaño que en examen previo.